Tomografía computada de tórax
Hallazgos: Árbol tráqueo-bronquial principal permeable. Catéter de quimioterapia en su extremo tal en vena cava superior. Nódulos sólidos de ambos lóbulos inferiores sin cambios (imagen 94 LID, imagen 85 LII). Opacidades lineales de aspecto cicatrizal bibasales. Superficies pleurales y pericardio sin alteraciones. No se observa linfonodos mediastínicos aumentados de tamaño. Linfonodo subaórtico calcificado. Corazón de tamaño normal. Grandes vasos mediastínicos de calibre y trayecto conservado. Esqueleto torácico sin lesiones traumáticas ni infiltrativas evidentes.
Impresión: Pequeños nódulos pulmonares de naturaleza determinada, estables en tamaño.